TC de tórax
Hallazgos: Arbol traqueobronquial principal permeable. No se observan imágenes de condensación. No se observa derrame pleural ni neumotórax. En la región basal y medial del lóbulo inferior derecho se observa un secuestro intralobar caracterizado por múltiples imágenes quísticas, algunas de ellas con niveles hidroaéreos, sin evidente comunicación con el árbol bronquial normal. Presenta vascularización por rama aberrante de aorta descendente de 7 mm de diámetro en su origen. Su drenaje venoso se realiza principalmente por vena pulmonar inferior derecha. En la región basal y medial izquierda, adyacente al diafragma izquierdo se identifica estructura sólida hiperdensa, de 5,9 x 2.4 cm, con aparente vascularización a través de rama aberrante de aorta descendente de 5 mm en su origen que se afina abruptamente y se asocia a drenaje venoso que cruza retroesofágica para desembocar en la aurícula izquierda a través de vena pulmonar inferior derecha y que posiblemente corresponde a un secuestro intralobar Aorta ascendente mide 33 mm. Tronco de la arteria pulmonar mide 29 mm. Linfonodos mediastínicos de tamaño normal. Corazón de tamaño normal, con leve desviación al lado izquierdo. Pectus excavatum. No se observa derrame pericárdico.
Impresión: Hallazgos compatibles con secuestro pulmonar basal bilateral. Nódulo pulmonar de carácter inespecífico. Pectus excavatum.